Hallazgos:
Atelectasia cicatricial en el segmento ápico posterior del lóbulo superior izquierdo. Opacidad focal en el segmento apical del lóbulo superior derecho, de aproximadamente 1 cm de diámetro.. Sus contornos son irregulares y mal definidos. Árbol traqueo bronquial principal pemreables. Calcificaciones parietales aórticas. Aumento de tamaño de la glándula tiroides. No se observan linfonodos mediastínicos aumentados de tamaño. Cámaras cardíacas de tamaño normal Placas calcificadas en las paredes aórticas.

Impresión:
Opacidad del lóbulo superior derecho. No es posible precisar si corresponde a patología inflamatoria o metástatis. Se sugiere control precoz. Ateromatosis cálcica aórtica.